Tomografía computada de tórax
Descripción de hallazgos: Tráquea y bronquios principales permeables. Escasas secreciones traqueales. Pulmones adecuadamente insuflados. No se observan focos de condensación. Nódulos de la língula, en segmento ápico posterior y en segmento basal lateral lóbulo derecho sin cambios. No se han agregado nódulos pulmonares sospechosos. Finas bandas parenquimatosas bibasales, sin cambios. Superficies pleurales sin alteraciones. Corazón de tamaño normal. Pericardio fina. Calcificaciones coronarias. Grandes vasos mediastínicos de trayecto y calibre normal. Asimetría de calibre de las venas yugulares internas, sin cambios. No se observan linfonodos aumentados de tamaño. Lesión lítica del cuerpo vertebral de T5. Artrodesis de T3-T7 con barras y tornillos. Nódulo del aspecto posterior del lóbulo tiroideo izquierdo, mide 16 mm.
Impresión: Estabilidad de tamaño de los nódulos pulmonares. Lesión lítica del cuerpo vertebral de T5 estabilizada con barras y tornillos. Resto del estudio sin cambios significativos